Informe de TC de tórax
Hallazgos: Cambios postquirúrgicos de lobectomía superior derecha. Stent de traquea distal y ambos bronquios fuentes permeable con algunas secreciones en su lumen. Aumento de tamaño de la masa hiliar derecha adyacente al tercio inferior y que rodea el bronquio fuente derecho, que determina oclusión del bronquio lobar medio y estenosis del bronquio lobar inferior derecho. Han aumentado en número, tamaño y densidad las múltiples opacidades nodulares sólidas y en vidrio esmerilado bilaterales, mayores en el hemicampo pulmonar derecho. Han aumentado de tamaño los focos de condensación y relleno alveolar de distribución peribroncovascular y subpleural del lóbulo medio, asociado a marcado engrosamiento del intersticio peribroncovascular, además de bronquiectasias cilíndricas con engrosamiento bronquial del lóbulo medio y segmento superior de lóbulo inferior derecho. Engrosamiento pleural nodular del aspecto posterior del seegmento superior del lóbulo inferior derecho. No identifico derrame pleural ni pericárdico. Corazón de tamaño normal. Ateromatosis coronaria, aórtica y de vasos supraaórticos. Grandes vasos mediastínicos de calibre conservado, sin cambios. Adenopatías mediastínicas, hiliares ni en cadena mamaria interna derecha, de mayor tamaño con respecto al estudio previo. No se identifican lesiones óseas de aspecto agresivo.
Impresión: Sin hallazgos sospechosos de una neumonia viral. Imágenes de condensación y en vidrio esmerilado en lóbulo medio, que impresionan corresponder a compromiso secundario. Aumento en número y tamaño de opacidades nodulares y engrosamiento irregular septal de predominio en campo pulmonar derecho sugerentes de compromiso secundario. Aumento de tamaño de la masa hiliar, con stent traqueal y con oclusión y estenosis de los bronquios lobar medio y lobar inferior derecho respectivamente. Adenopatías mediastínicas bilaterales, de mayor tamaño